Hallazgos:
Árbol tráqueo-bronquial principal permeable. Tronco de arteria pulmonar de calibre aumentado, mide hasta 4 cm. Nódulo de 3 y 2 mm en el lobulo medio. Nódulo de 3 mm en el segmento superior del lobulo inferior derecho. Pequeña banda atelectasica basal izquierda. No se observa derrame pleural. No se observa linfonodos mediastínicos aumentados de tamaño. Corazón de tamaño normal. Calcificaciones parietales aorticas.

Impresión:
Nódulos pulmonares de aspecto inespecifico. Dilatacion del tronco de la arteria pulmonar ¿Hipertensión pulmonar?